Informe de TC de tórax

Descripción de hallazgos:
Árbol traqueo bronquial permeable. Grandes vasos mediastínicos y sus principales ramas de calibre conservado. Se observa como variante anatómica una arteria subclavia derecha aberrante. Cámaras cardíacas de adecuada amplitud. No observo linfonodos mediastínicos ni hiliares aumentados de tamaño. Se observa esófago con contenido líquido en todo su trayecto. No se observa derrame pleural ni neumotórax. A nivel basal en ambos lóbulos inferiores, predominantemente al lado derecho se observa tenues engrosamientos septales y patrón en vidrio esmerilado cortical que se reduce parcialmente en decúbito prono. Pequeño nódulo de 4 mm calcificado a nivel de segmento apical del lóbulo superior derecho adyacente al mediastino. Nódulo de 2 mm calcificado a nivel del segmento superior del lóbulo inferior derecho a nivel subpleural.

Impresión:
Hallazgos en bases pulmonares pudieran corresponder a compromiso intersticial pulmonar inicial en relación a su colagenopatia. Nódulos pulmonares de aspecto benigno. Hallazgos descritos en esófago pudiera corresponder a trastorno motor.